Informe de TC de tórax
Hallazgos: Vía aérea principal permeable. No se observan imágenes de condensación. No se observa derrame pleural ni neumotórax. Grandes vasos mediastínicos de trayecto y calibre conservados. Corazón de tamaño normal. Linfonodos mediastínicos de tamaño normal. Pequeño nódulo hipodenso tiroideo izquierdo de 2 mm. Severa deformidad de la pared torácica dada principalmente por severa alteración de la estructura de alineamiento de los cuerpos vertebrales concordante con el diagnóstico de referencia.